Informe de TC de tórax
Hallazgos: Árbol traqueo-bronquial principal permeable. Pulmones adecuadamente insuflados, sin imágenes de condensación ni nódulos mayores de 4 mm. Opacidades reticulares periféricas bilaterales asociadas a mínimo panal y bronquiectasias por tracción en lóbulos inferiores, sin un claro gradiente apico basal. Superficies pleurales y pericardio sin alteraciones. Corazón de tamaño normal. Ateromatosis cálcica de arterias coronarias. Aorta torácica de calibre conservado. El tronco de la arteria pulmonar mide 30 mm. Ateromatosis cálcica en arco aórtico y aorta descendente. No se observan linfonodos mediastínicos aumentados de tamaño. Nódulo hipodenso en lóbulo tiroideo derecho de 5 mm. Esqueleto torácico sin lesiones traumáticas ni infiltrativas evidentes.
Impresión: Signos de enfermedad pulmonar intersticial difusa con elementos de fibrosis pulmonar, sin patrón característico de UIP (sin predominio basal), lo que plantea la posibilidad de una causa secundaria. Leve aumento de calibre de la arteria pulmonar. Nódulo tiroideo derecho. Evaluar en forma dirigida.